TC DE TÓRAX

HALLAZGOS:
Artefacto de movimiento. Vía aérea principal permeable. No se observa imágenes de condensación. No se observa derrame pleural ni neumotorax. Aorta torácica permeable y de calibre conservado. Defecto de llene en rama arteria pulmonar para el segmento basal posterior del lóbulo inferior derecho, con extensión a ramas subsegmentarias, compatible con trombo. El tronco de la arteria pulmonar mide aproximadamente 23 mm. Corazón de tamaño normal. Linfonodos mediastínicos de tamaño normal.

IMPRESIÓN:
Tromboembolismo pulmonar segmentario derecho sin signos de sobrecarga ventricular.